Informe de TC de tórax
Hallazgos: Árbol tráqueo-bronquial principal con áreas de impactación mucosa. Paredes bronquiales engrosadas. Impactación mucosa de la vía aérea en los segmentos basal lateral y basal anterior del lóbulo inferior derecho. Derrame pleural bilateral. En el lado derecho se ha instalado catéter de drenaje pleural y ha disminuido el derrame en este lado. Atelectasia de los segmentos basales de los lóbulos inferiores izquierdos en relación al derrame Leve enfisema centrolobulillar. Engrosamiento leve de los septos interlobulillares, de contorno liso y bien definidos. Corazón aumentado de tamaño, con leve derrame pericárdico. Arteria pulmonar dilatada, mide 35 mm de diámetro. La aorta descendente mide 30 mm. Ateromatosis aorto coronaria. Catéter venoso derecho con extremo distal insinuado en aurícula derecha. Sonda enteral avanzada hasta estómago. No se observa linfonodos mediastínicos aumentados de tamaño. Líquido peritoneal perihepático y periesplénico. Signos de daño hepático crónico.
Impresión: Derrame pleural bilateral, a derecha menor cuantía que en el estudio anterior. Atelectasias de los segmentos basales de ambos lóbulos inferiores en relación al derrame. Signos de edema intersticial. Dilatación bronquial e impactación mucosa en el lóbulo inferior derecho. Resto sin cambios.